TC de tórax
Antecedentes: Tuberculosis pulmonar.
Hallazgos: Focos de condensación en los lóbulos superiores, algunos de aspecto nodular, cavitados, asociados a nódulos centrolobulillares y opacidades nodulares peribronquiales con aspecto de una TBC pulmonar. Derrame pleural derecho leve con engrosamiento difuso de la pleura y cambios inflamatorios del tejido adiposo subpleural. No se observan adenopatías hiliares o mediastínicas. Aorta torácica y arteria pulmonar de calibre conservado. Corazón de tamaño normal. Estructura ósea a ósea sin lesiones destructivas o infiltrativas.
Impresión diagnóstica: Las alteraciones visualizadas son altamente sospechosas de una tuberculosis pleuropulmonar.